TC de tórax

Hallazgos:
Tráquea y bronquios principales permeables. Pequeños focos de aumento de la atenuación en vidrio esmerilado subpleurales en segmentos basales posteriores de ambos lóbulos inferiores, de predominio izquierdo. No han aparecido nódulos pulmonares ni focos de condensación. Superficies pleurales sin alteraciones. Corazón de tamaño normal, no se identifica derrame pericárdico. Grandes vasos mediastínicos permeables, de trayecto y calibre conservados. No se identifican linfonodos mediastínicos aumentados de tamaño. Esqueleto torácico sin lesiones de aspecto agresivo.

Impresión diagnóstica:
Examen sin evidencia de diseminación torácica de primario conocido. Pequeños focos en vidrio esmerilado en lóbulos inferiores, pudieran ser de etiología inflamatoria.